TC de tórax

Descripción de hallazgos:
Árbol traqueo-bronquial principal permeable. Pulmones sin imágenes de condensación ni nódulos sospechosos. Atelectasias de gran parte de los lóbulos inferiores, especialmente del derecho. Leve enfisema centrolobulillar bilateral, de predominio en lóbulos superiores. Moderado derrame pleural bilateral, mayor a derecha, con densidad líquido. El derrame pleural izquierdo presenta contornos convexos en el lóbulo superior. Áreas de engrosamiento pleural, anterior, postero-inferior y diafragmático bilaterales, con algunas calcificaciones en su espesor. Corazón aumentado de tamaño. Leve derrame pericárdico. Leve aumento de calibre del tronco pulmonar hasta 31 mm. Placas calcificadas aórticas, en vasos supraaórticos y coronarios. Adenopatía paratraqueal inferior izquierda de 12 mm. Esqueleto torácico sin lesiones traumáticas ni infiltrativas evidentes. Espondilosis y osificación en el aspecto anterior de cuerpos vertebrales dorsales medios sugerentes de DISH. Pequeño nódulo hipodenso tiroideo izquierdo de 4 mm. Hígado aumentado de tamaño, de bordes romos, con prominencia del lóbulo izquierdo y del lóbulo caudado. Leve cantidad de líquido libre peritoneal perihepático, periesplénico y en goteras parietocólicas.

Impresión diagnóstica:
Moderado derrame pleural bilateral de mayor a derecha; a izquierda con signos de loculación. Engrosamientos pleurales bilaterales, algunos con calcificaciones, considerar enfermedad pleural por asbesto. Leve enfisema pulmonar. Adenopatía mediastínica, inespecífica. Cardiomegalia. Leve derrame pericárdico. Ateromatosis aortica y coronaria. Leve dilatación del tronco de la arteria pulmonar. Signos de daño hepático crónico asociado a ascitis.